Hallazgos: Tráquea y bronquios principales permeables. Masa pulmonar cavitada ubicada en la periferia del segmento anterior del lóbulo superior derecho. Mide 3 cm de diámetro mayor, presenta un nivel líquido en su interior y su pared mide 5 mm en su porción más delgada. Contacta la pleura y causa retracción de ésta. Presenta bordes irregulares y se observan algunos tractos lineales hacia la superficie pleural. No se observa derrame pleural ni neumotórax. Corazón de tamaño normal. Vena cava superior permeable. Aorta torácica y ramas principales permeables, de calibre normal. No se observa derrame pericárdico. No hay linfonodos mediastínicos mayores de 10 mm. Clips quirúrgicos metálicos en ambas regiones mamarias y en lecho vesicular.
Impresión: Masa pulmonar cavitada del lóbulo superior derecho, cuyo diagnóstico diferencial incluye infección versus neoplasia.